Tomografía computada de tórax

Hallazgos:
Árbol traqueo-bronquial principal permeable. Parénquima pulmonar sin imágenes de condensaciones. Varios nódulos pulmonares bilaterales pequeños, hasta 7 mm en el segmento basal anterior del lóbulo inferior derecho, principalmente subpleurales y en lóbulos superiores. no se observa derrame pleural. Pericardio sin alteraciones. Corazón y grandes vasos mediastínicos sin alteraciones. Calcificaciones en arterias coronarias y del anillo mitral. Linfonodos mediastínicos de tamaño conservado. Foco de enostosis en T6. Compromiso óseo mixto en el cuerpo vertebral C7. Pequeña hernia de Bochdalek derecha. Nódulos tiroideos izquierdos hipodensos, el mayor de 14 mm.

Impresión:
Nódulos pulmonares bilaterales de naturaleza indeterminada. Lesión ósea mixta vertebral cervical inferior. Ateromatosis coronaria. Nódulos tiroideos izquierdos.